TC DE TÓRAX
HALLAZGOS: Extenso foco de condensación en ambos lóbulos inferiores. También se observa opacidades de relleno alveolar parcialmente confluentes en el lóbulo medio y en el segmento posterior del lóbulo superior derecho. En ambos lóbulos superiores se observa además pequeños focos de condensación lobulillares, algunos de configuración nodular y en relación a estructuras vasculares ¿émbolos sépticos? El árbol traqueobronquial principal se observa permeable. Tubo endotraqueal en posición adecuada. Acúmulo de secreciones en la pared posterior de la tráquea a nivel de la carina. Sonda naso-gástrica avanzada hasta abdomen, enrollada en estómago. No se observa derrame pleural. Las estructuras vasculares mediastínicas no presentan alteraciones. No se observa linfonodos mediastínicos aumentados de tamaño.